INFORME DE TC DE TÓRAX

HALLAZGOS:
La raíz aórtica es de morfología tricúspide, y tamaño normal. Aorta ascendente de calibre normal, sin evidencia de hematoma ni disección. Arco aórtico presenta, origen conjunto del tronco arterial braquio cefálico y la carótida común izquierda, no hay alteraciones parietales ni tampoco evidencias de disección. Aorta descendente de calibre normal. La arteria pulmonar es de calibre normal, sin evidencias de tromboembolismo. Tráquea y bronquios principales permeables, nódulos pulmonares en ambos campos, a modo de ejemplo hay un nódulo de 5 mm, basal posterior del lóbulo inferior derecho, nódulo subpleural de 4 mm en el segmento anterior del lóbulo superior derecho y otro de 6 mm en el segmento superior del lóbulo inferior izquierdo, además de otros nódulos más pequeños en ambos campos. Mediastino libre sin masas ni adenopatías. No hay derrame pleural ni pericárdico.

IMPRESIÓN:
Examen sin evidencias de sindrome aórtico agudo ni tromboembolismo pulmonar. Múltiples nodulares pulmonares bilaterales, de aspecto indeterminado, de acuerdo con evaluación clínica eventualmente controlar.